TC de tórax
Hallazgos: Árbol traqueo-bronquial principal permeable. En los nódulos calcificados en lóbulos superiores, benignos. No se observa nódulos sospechosos ni focos de condensación. Cambios postquirúrgicos de resección de parénquima pulmonar del LM y de la língula. Superficies pleurales sin alteraciones. Leve derrame pericárdico. Corazón de tamaño levemente aumentado. Calcificaciones en arterias coronarias. Grandes vasos mediastínicos de trayecto y calibre normales. Linfonodos mediastínicos de tamaño conservado. No se observa lesiones óseas traumáticas ni destructivas.
Impresión: Leve derrame pericárdico. Ateromatosis coronaria.